HALLAZGOS:
Árbol tráqueo-bronquial principal permeable. Grandes vasos mediastínicos de trayecto y calibre normal. Pulmones bien insuflados. Opacidades en vidrio esmerilado difusas bilaterales , leve compromiso intersticial reticular periferico. No se observa derrame pleural. No se observa linfonodos mediastínicos aumentados de tamaño. Corazón de tamaño normal.

IMPRESIÓN DIAGNÓSTICA:
Hallazgos altamente sugerentes de neumonia - COVID 19.